TC de tórax

Hallazgos:
Vía aérea permeable. No se observan focos de condensación. Persisten nódulos pulmonares de similar tamaño y otros han disminuido. Leve derrame pleural izquierdo y atelectasia adyacente. Aorta de trayecto y calibre normal. Aterosclerosis aórtica y coronaria. Arteria pulmonar de calibre conservado. Vía venosa en vena cava superior. Corazón de tamaño normal. Linfonodos hiliares y mediastínicos normales. Esófago de grosor conservado. Estructura ósea sin lesiones cambios degenerativos en articulación esternal con importante proliferación ósea. Se ha resuelto la colección paravertebral superior izquierda y se observa leve aumento de partes blandas en la zona.

Impresión diagnóstica:
Leve derrame pleural izquierdo. Disminución de tamaño de algunos nódulos pulmonares.